Tomografía computada de tórax

Antecedentes clínicos:
Lesión lítica de T4 operado. Adenocarcinoma.

Hallazgos:
Tráquea y bronquios principales permeables. No se observan focos de condensación Numerosos nódulos pulmonares sólidos de distribución preferentemente basal. A derecha, mayor de ellos ubica en el segmento basal posterior, adyacente a la superficie mediastínica, mide 13 mm hiliar (imagen 233) izquierda central en relación al bronquio del segmento basal lateral, también de 13 mm. (Imagen 214) Superficies pleurales normales, sin derrame. Aorta torácica y arteria pulmonar de calibre conservado. Corazón de tamaño normal. Adenopatías cervicales inferiores que tienden a formar conglomerados, de hasta 19 mm de diámetro. Adenopatías mediastínicas e hiliares bilaterales, de mayor tamaño en la región subcarinal, de 15 mm y de hasta 16 mm en el hilio derecho. Aplastamiento de la cuarta vértebra dorsal, con focos líticos y escleróticos. Fijación vertebral posterior con barras metálicas y tornillos en los cuerpos de D2/D3 - D5/D6.

Impresión diagnóstica:
Nódulos pulmonares bilaterales compatibles con localizaciones secundarias. Adenopatías hiliares, mediastínicas y cervicales inferiores. Sus características tomográficas plantean el diagnóstico diferencial con una enfermedad linfoproliferativa.